Informe de TC de tórax
Hallazgos: Respecto a estudio anterior, han desaparecido las adenopatías mediastínicas e hiliares descritas previamente, al igual que los nódulos pulmonares visualizados en el estudio anterior, persistiendo las tenues opacidades en vidrio esmerilado periféricas en ambos campos pulmonares y la opacidad focal nodular de 8 mm en el segmento posterior del lóbulo superior derecho. Aisladas atelectasias subsegmentarias en lóbulos superior e inferior derechos. Tráquea y bronquios principales permeables, de calibre normal. Los grandes vasos mediastínicos se encuentran permeables, de trayecto y calibre normales. La arteria pulmonar mide 23 mm. Corazón de tamaño normal, sin derrame pericárdico. No se observa derrame pleural ni neumotórax. Estructura ósea sin hallazgos relevantes que consignar.
Impresión diagnóstica: Control de sarcoidosis, con desaparición de las adenopatías mediastínicas e hiliares, y de los nódulos pulmonares descritos previamente. Persistencia de densidades en vidrio esmerilado periféricas en ambos campos pulmonares, que pueden estar en contexto de una enfermedad pulmonar difusa inicial.